Tomografía computada de tórax

Hallazgos:
Vía aérea principal permeable. Escasas secreciones traqueobronquiales. Persisten de similar extensión las opacidades pulmonares bilaterales peribroncovasculares y periféricas, pero que han disminuido en densidad respecto a control previo. Este compromiso muestra focos peribronquiales y periféricos, alguno de estos últimos en bandas subpleurales asociados a leve distorsión de la arquitectura pulmonar y disminución de volumen. No se han agregado nuevos focos de condensación, identificando sólo una nueva opacidad nodular en lóbulo superior derecho (imagen 50). No se aprecia derrame pleural ni pericárdico. Cardiomegalia de predominio izquierdo. Calcificaciones coronarias, aórticas y en vasos supraaórticos.. Dilatación del tronco arteria pulmonar y sus ramas de hasta 42 mm, las cuales además muestran calcificaciones parietales. Adenopatías mediastínicas e hiliares bilaterales, sin variaciones. Resto sin cambios.

Impresión:
Similar extensión y disminución en densidad de las múltiples opacidad pulmonar bilateral. Dentro de la progresión se observa algunos hallazgos que han sido descritos como elementos de organización en patología covid 19. Signos de hipertensión pulmonar crónica severa con calcificaciones del territorio vascular pulmonar. Resto sin cambios significativos que consignar.